Hallazgos:
Aorta torácica de calibre y trayecto conservados en todos sus segmentos, no hay signos de disección ni hematoma mural a o úlcera penetrante. Troncos supraaórticos de origen convencional, permeables en el segmento visible. Tronco de la arteria pulmonar de 23 mm de diámetro. No se observan defectos de llene en arterias pulmonares. Arterias bronquiales de calibre aumentado, miden hasta 3.4mm de diámetro. Corazón de tamaño normal. Linfonodos mediastínicos de tamaño normal. Superficies pleurales y pericardio sin alteraciones. Árbol traqueo-bronquial principal permeable. Pulmones adecuadamente insuflados, sin imágenes de condensación. Leve enfisema centrolobulillar. Quistes pulmonares derechos, el mayor de ellos de 11mm de diámetro. Nódulos pulmonares bilaterales menores a 3mm. Opacidad nodular de 6mm en el lóbulo medio. Esqueleto torácico sin lesiones. Pequeña hernia de Bochladek derecha con contenido adiposo. Quistes hepáticos de aspecto simple. Aneurisma de arteria esplénica de su tercio distal, de 11 mm. Leve aumento de calibre de pelvis renal y uréter proximal a izquierda. Signos de mastectomía izquierda.

Impresión:
Examen sin evidencias de disección ni hematoma intramural aórtico. Pequeños nódulos pulmonares bilaterales de aspecto indeterminado. Dilatación de arterias bronquiales. Leve aumento de calibre de pelvis renal y uréter proximal a izquierda.